Informe de TC de tórax

Descripción de hallazgos:
Árbol tráqueo bronquial principal permeable. Algunas zonas aisladas de impactación mucosa en bronquios segmentarios. Enfisema centrolobulillar y paraseptal de predominio en lóbulos superiores y bulas apicales, sin variación. No se observa focos de condensación ni nódulos sospechosos. Superficies pleurales y pericardio sin alteraciones. Corazón de tamaño normal. Grandes vasos mediastínicos de calibre y trayecto normales. Placas parietales calcificadas aórticas. No se identifica linfonodos mediastínicos aumentados de tamaño. Esqueleto torácico sin lesiones infiltrativas.

Impresión diagnóstica:
Examen sin evidencias de diseminación torácica de primario conocido. Enfisema pulmonar moderado con bulas apicales, sin cambios significativos. Ateromatosis aortica.